TC DE TÓRAX

DESCRIPCIÓN DE HALLAZGOS:
Árbol traqueo-bronquial principal permeable. No se observa imágenes de condensación. Nódulo subpleural en vidrio esmerilado de 5 mm en el segmento superior del lóbulo inferior derecho (imagen 134). Superficies pleurales y pericardio sin alteraciones. No se observa derrame pleural. Grandes vasos mediastínicos de trayecto y calibre normal. Corazón de tamaño normal. No se observa linfonodos mediastínicos aumentados de tamaño. No se aprecian lesiones traumáticas ni destructivas en el esqueleto torácico. Algunos cambios degenerativos de la columna dorsal.

IMPRESIÓN:
Pequeño nódulo pulmonar subsólido derecho, de naturaleza indeterminada.